HALLAZGOS: Artefacto por movimiento respiratorio. Árbol tráqueo-bronquial principal permeable. Atelectasias subsegmentarias a derecha y atelectasia de los segmentos basal ántero-medial y posterior del LII. No se identifica imágenes de condensación. Nódulo sólido de 6 mm en el segmento basal lateral del lóbulo inferior derecho (imagen 70) y otro de 5 mm (imagen 75) en el mismo segmento. Pequeño nódulo subpleural de 5 mm en el segmento lateral del lóbulo medio. Superficies pleurales y pericardio sin alteraciones. Derrame pleural laminar izquierdo. Corazón de tamaño conservado. Grandes vasos mediastínicos de trayecto y calibre normal. No se identifica linfonodos mediastínicos aumentados de tamaño. Esqueleto torácico sin lesiones traumáticas ni infiltrativas evidentes. Catéter venoso central yugular derecho con su extremo distal en vena cava superior. Sonda enteral avanzada a abdomen.
IMPRESIÓN: Atelectasias bibasales. Pequeños nódulos pulmonares derechos de naturaleza indeterminada.